TC DE TÓRAX
DESCRIPCIÓN DE HALLAZGOS: Árbol tráqueo-bronquial principal permeable. Tubo endotraqueal a aprox. 2 cm de la carina. Grandes vasos mediastínicos de trayecto conservado. Dilatación del tronco y ambas ramas principales. Pulmones poco insuflados. Se observa leve derrame pleural bilateral, mayor a derecha, asociado a condensaciones atelectásicas de todos los segmentos basales del LID, de todo el LII y segmento inferior del LSI. No se observa linfonodos mediastínicos aumentados de tamaño. Corazón aumentado de tamaño. Sonda nasogástrica avanzada a estomago.
IMPRESIÓN: Derrame pleural bilateral. Condensación de ambos lóbulos inferiores, con componente atelectasico.